Hallazgos: Arbol traqueobronquial principal permeable. Estructuras vasculares mediastínicas sin alteraciones, salvo algunas placas calcificadas en las paredes aórticas. Arteria pulmonar de calibre normal. No se observan linfonodos mediastínicos aumentados de tamaño. Insuflación pulmonar adecuada. No se observa nódulos o masas pulmonares. No se observa derrame pleural. Cámaras cardiacas de tamaño dentro de rangos normales.